TC de tórax
Descripción de hallazgos: Vía aérea principal permeable. No se identifica focos de condensación ni nódulos pulmonares mayores de 5 mm. Pequeña atelectasia subsegmentaria basal izquierda. No se observa derrame pleural ni pericárdico. Corazón de tamaño normal. Grandes vasos mediastínicos de calibre normal. No se observa linfonodos mediastínicos aumentados de tamaño. Esqueleto torácico sin lesiones infiltrativas.
Impresión: Examen sin hallazgos patológicos.